Informe de TC de tórax
Descripción de hallazgos: Aorta ascendente dilatada. La raiz mide 2,4 cm a nivel del anillo, 4,3 cm en la porcion sinusal y 4 cm en la unión sinotubular. El diámetro maximo de la aorta ascendente es de 5 cm. y de 3,7 cm proximal a la emergencia del tronco arterial braquiocefalico derecho. No se observan imágenes sugerentes de disección ni de hematoma intramural. La aorta descendente presenta calibre normal con algunas placas de ateroma calcificadas en su pared. Corazón de tamaño normal, con aumento del grosor de las paredes ventriculares izquierdas. Arbol traqueobronquial principal permeable. No se observan adenopatías mediastínicas. Tráquea y bronquios principales permeables. Pulmones bien insuflados. No se observan focos de condensación ni signos de derrame pleural.
Impresión: Aneurisma de la aorta ascendente sin signos de complicación actual.